Antecedentes:
Cardiópata, cuatro by-pass, tromboembolismo pulmonar por cintigrama reciente, disnea. Se cuenta con Angiotc del 4 de enero de 2019.

Descripción de hallazgos:
Adecuado contraste de la arteria pulmonar y sus ramas, sin identificarse defectos de llene sugerentes de trombos. Aorta torácica de calibre normal, permeable, con placas de ateroma parcialmente calcificadas en la porción descendente, sin flap de disección, hematoma intramural ni cambios inflamatorios. Orígenes de los troncos supraaórticos, tronco celíaco, arteria mesentérica superior y arterias renales permeables. Corazón de tamaño conservado, con aumento de grosor de la pared del VI. Ateromatosis coronaria y signos de revascularización miocárdica, los by-pass coronarios impresionan permeables. Calcificaciones en los velos de la válvula aórtica. No se observa adenopatías. Linfonodo calcificado subcarinal. No se observa derrame pleural ni neumotórax. Vía aérea principal permeable, con algunas secreciones en la tráquea. No se observa focos de condensación ni nódulos pulmonares de morfología sospechosa. Alambres de esternotomía continuos. No se observa lesiones óseas de aspecto agresivo. Fractura no desplazada con signos de consolidación en evolución del sexto arco costal anterior izquierdo y dudosa del quinto arco. Calcificaciones en el hilio esplénico.

Impresión diagnóstica:
Ateromatosis aortocoronaria. Hipertrofia ventricular izquierda. Fractura costal izquierda con signos de consolidación en evolución.